Informe de TC de tórax
Hallazgos: Traquea y bronquios permeables, de calibre normal. No se observan focos de condensación. Nódulo de 4 mm en el lóbulo inferior izquierdo que estaba presente en tomografía anterior, sin cambios (imagen 192) Superficies pleurales normales, sin derrame. Aorta torácica y arteria pulmonar de calibre conservado. Placas de ateroma en la pared aórtica y arterias coronarias Corazón de tamaño normal. Linfonodos hiliares y mediastínicos de tamaño normal. Cambios retrocrurales aumentados de tamaño, de leve menor tamaño que en estudio previo, uno de ellos de 10 mm actualmente mide 8 mm en el eje menor. No se identifican lesiones óseas.
Impresión: Pequeño nódulo pulmonar izquierdo inespecífico. Adenopatías retrocrurales de leve menor tamaño